Tomografía computada de tórax
Hallazgos: Tráquea y bronquios principales permeables. La masa del segmento posterior de lóbulo superior derecho ha disminuido de tamaño (Antes 36 x 36 x 40 mm, ahora 31 x 32 x 28 mm de longitud máxima en sus ejes longitudinal, lateral y anteroposterior respectivamente). Ya no se observa el pequeño nódulo satélite. Persiste la amputación del bronquio segmentario y la retracción pleural. No se observan nuevos nódulos pulmonares. Enfisema centrolobulillar y paraseptal leve, sin cambios. Hernias diafragmáticas posteriores con ascenso adiposo y del polo superior renal bilateral, sin cambios. No se identifica derrame pleural ni pericárdico. Corazón de tamaño normal. Grandes vasos mediastínicos permeables de calibre conservado. Ateromatosis aórtica y de los vasos supraaórticos. No se observa trombos en las ramas principales de la arteria pulmonar. Reservorio de quimioterapia localizado en el plano superficial pectoral derecho, con extremo distal del catéter en vena cava superior. No se observan lesiones óseas traumáticas ni infiltrativas. Hernia hiatal por deslizamiento.
Impresión diagnóstica: Disminución de tamaño de la masa del lóbulo superior derecho. Enfisema pulmonar. Hernia hiatal y hernias de Bochdalek bilaterales. Ateromatosis aórtica y de los vasos supraaórticos.